Tomografía computada de tórax

Hallazgos:
Examen técnicamente adecuado, con buena opacificación de la arteria pulmonar y sus ramas. No se observan defectos de llene en el árbol arterial pulmonar compatibles con trombos. Tronco de la arteria pulmonar de 26 mm de diámetro. Cámaras cardiacas de tamaño conservado, con relación VD/VI < 1. Ateromatosis coronaria. Pericardio sin alteraciones. Grandes vasos mediastínicos sin alteraciones. Algunas placas calcificadas en aorta descendente y origen de vasos supraaórticos. Leve cantidad de líquido y gas en el mediastino, no se observan colecciones. Leve derrame pleural bilateral. Leve engrosamiento pleural izquierdo en relación a trayecto remanente de tubo pleural. No se observan adenopatías mediastínicas, hiliares ni axilares. Árbol traqueo-bronquial principal permeable. No se observa imágenes de condensación ni nódulos pulmonares sospechosos. Opacidad en vidrio esmerilado de 10 mm ubicado en segmento apicoposterior de lóbulo superior izquierdo. Atelectasias parciales de segmentos basales posteriores de ambos lóbulos inferiores. Fracturas de la primera y segunda costilla izquierda. Catéter yugular derecho con extremo distal en vena cava superior. Nódulo cortical renal derecho de 32 de aspecto sólido.

Impresión diagnóstica:
Examen sin evidencias de tromboembolismo pulmonar. Pequeño foco de vidrio esmerilado en el lóbulo superior izquierdo posiblemente inflamatorio. Derrame pleural bilateral leve. Atelectasias parciales de lóbulos inferiores. Ateromatosis aortocoronaria. Fracturas costales izquierdas. Nódulo sólido cortical renal derecho que se sugiere estudiar.